TC DE TÓRAX

ANTECEDENTES CLÍNICOS:
Obs tromboembolismo pulmonar.

HALLAZGOS:
En el territorio vascular pulmonar no se observan defectos de llene que sugieran tromboembolismo. El tronco de la arteria pulmonar es de calibre normal, mide 29 mm. Aorta torácica de trayecto y calibre conservado. Corazón de tamaño normal. La relación VD - VI es menor de 1. No se observa derrame pericárdico. Linfonodos hiliares y mediastínicos de tamaño normal. Tráquea y bronquios permeables, de calibre normal. Parénquima pulmonar sin focos de condensación ni nódulos sospechosos. No se observa derrame pleural. Esteatosis y quistes hepáticos como hallazgo incidental.

IMPRESIÓN DIAGNÓSTICA:
Examen sin hallazgos de tromboembolismo pulmonar.